TC DE TÓRAX
HALLAZGOS: Árbol tráqueo-bronquial principal permeable. Grandes vasos mediastínicos de trayecto y calibre normal. Pulmones bien insuflados, sin imágenes de condensación. Nódulo sólido de 5 mm en el segmento lateral del lóbulo medio Derrame pleural laminar ocupando ambos senos costofrenicos posteriores. No se observa linfonodos mediastínicos aumentados de tamaño. Corazón de tamaño normal.
IMPRESIÓN: Examen sin hallazgos sugerentes de neumonia. Derrame pleural laminar bilateral. Pequeño nodulo pulmonar de naturaleza indeterminada.